INFORME DE TC DE TÓRAX

HALLAZGOS:
Tráquea y bronquios principales permeables. Persisten tenues opacidades centrolobulillares de predominio en lóbulos superiores, sin variaciones significativas. Trazas de enfisema centroacinar, estable. Pequeñas opacidades nodulares bilaterales menores de 3mm, algunas de morfología poligonal, sin cambios significativos. Grandes vasos del mediastino de calibre conservado. Tronco de la arteria pulmonar mide 24 mm. Corazón de tamaño normal. No han aparecido adenopatías mediastínicas ni hiliares. Superficies pleurales sin alteraciones y pericardio sin alteraciones. Catéter venoso yugular derecho con extremo en la unión cavo atrial.

IMPRESIÓN DIAGNÓSTICA:
Pequeñas opacidades nodulares centrolobulillares bilaterales y mínimo enfisema, estables.